TC de tórax
Hallazgos: Árbol tráqueo bronquial principal permeable. El tubo endotraqueal se encuentra a 3 cm de la carina. Atelectasias de los segmentos posteriores de los lóbulos inferiores secundarias a derrame pleural bilateral. El resto del parénquima pulmonar es de densidad conservada, no observando focos de condensación ni masas. Pequeña área de aumento de la densidad en vidrio esmerilado en el segmento lingular superior con aspecto de una banda atelectásica. Vía venosa central que ingresa por la yugular izquierda con su extremo distal en vena cava superior. Vasos mediastínicos de calibre y trayecto conservado. Ateromatosis cálcica en el cayado aórtico. No se observa adenopatías mediastínicas. Cámaras cardiacas de tamaño dentro de límites normales. No se observa neumotórax. Sonda enteral con extremo en el estomago.
Impresión: Derrame pleural bilateral de leve cuantía con condensación atelectasica de los lóbulos inferiores.